Tomografía computada de tórax
Hallazgos: Traquea y bronquios principales permeables. Leve a moderado derrame pleural bilateral asociado a condensación en los lóbulos inferiores en relación al derrame. En el resto del parénquima no se observan focos de condensación. Grandes vasos de configuración y calibre conservado. Corazón de tamaño normal. Vía venosa con extremo en vena cava. No se observan linfonodos hiliares o mediastínicos aumentados de tamaño.
Impresión: Condensación en segmentos posteriores de ambos lóbulos inferiores asociado a derrame pleural.